TOMOGRAFÍA COMPUTADA DE TÓRAX
DESCRIPCIÓN DE HALLAZGOS: El árbol traqueobronquial es de calibre normal, existe contenido espumoso con aspecto de secreciones a nivel de la tráquea cérvico-torácica. Resto de árbol traqueobronquial con adecuada permeabilidad. A nivel del parénquima pulmonar no observo áreas de condensación ni masas, nódulo “en vidrio esmerilado” basal posterior derecho, de 5 mm. Nódulo parcialmente calcificado, de 4 mm en segmento anterior de lóbulo superior derecho. Nódulo poligonal de 4 mm en plano cisural mayor a izquierda. A nivel del mediastino se observan adenopatías paratraqueales superiores e inferiores, prevasculares, en ventana aortopulmonar, subcarinales y en ambos hilios pulmonares .de hasta 12 mm de diámetro menor, sin signos de abscedación ni confluencia nodal. También se observan adenopatías en ubicación paraaórtica derecha, cercano a la unión tóraco-abdominal, y adenopatías paracardiacas anteriores, de hasta 10 mm. Voluminosas adenopatías en ambas regiones axilares. Grandes vasos mediastínicos de calibre normal, permeables. Calcificaciones ateromatosas en arterias coronarias y arco aórtico. Corazón de tamaño normal. No hay derrame pericárdico. No observo lesiones óseas.
IMPRESIÓN: Pequeños nódulos pulmonares de aspecto tomográfico indeterminado. Adenopatías mediastínicas e hiliares, las de mayor tamaño en ubicación paraaortica baja A derecha. Ateromatosis coronaria.